HALLAZGOS:
Aorta torácica de calibre y trayecto conservados en todos sus segmentos. No se identifica flap de disección. Tronco de la arteria pulmonar de 29 mm de diámetro. Corazón de tamaño normal. Adenopatías paratraqueal inferior derecha y subcarinal, de 14 mm cada una. Superficies pleurales y pericardio sin alteraciones. No se observa derrame pleural ni neumotórax. Árbol traqueo-bronquial principal permeable. Pulmones sin imágenes de condensación ni nódulos. Atelectasias subsegmentarias en lóbulo medio y língula inferior Barras y tornillos de osteosíntesis en la columna vertebral dorsolumbar.

IMPRESIÓN DIAGNÓSTICA:
Examen sin evidencias de patología aórtica aguda. Adenopatías mediastínicas, inespecíficas. Atelectasias subsegmentarias bilaterales.